Descripción de hallazgos: Aorta y grandes vasos supraaórticos de trayecto y calibre conservado. Artefactos de movimiento en aorta ascendente. La aorta ascendente mide 27 mm. y la descendente 22 mm. El tronco de la arteria pulmonar mide 29 mm. Corazón de tamaño normal. Pericardio fino. No se observa linfonodos mediastínicos aumentados de tamaño. Tráquea y bronquios permeables, de calibre conservado. Condensación en segmentos posterior y lateral de ambos lóbulos inferiores. Condensación en el lóbulo medio asociado a disminución de volumen. Banda lineal de aspecto atelectásico en la língula. Leve ascenso del hemidiafragma derecho. No se observa derrame pleural.
Impresión: Examen sin hallazgos sugerentes de disección aórtica. Condensación en ambos lóbulos inferiores y el lóbulo medio sugerente de neumonía.